Tomografía computada de tórax

Hallazgos:
Vía aérea principal permeable. No se observa focos de condensación. Opacidades en vidrio esmerilado bibasales de aspecto hipoventilatorio. Leve enfisema pulmonar centrolobulillar. Nódulo pulmonar sólido de 4 mm en el segmento superior del lóbulo inferior izquierdo y de 3 mm en el segmento basal anterior del lóbulo inferior derecho. No se observa derrame pleural ni nódulos pleurales. Grandes vasos mediastínicos permeables y de calibre conservado. Placas de ateroma parcialmente calcificadas parietales aórticas y en los troncos supraaórticos. Corazón de tamaño normal, no se observa derrame pericárdico. Calcificaciones en arterias coronarias. No se observa adenopatías. No se observan lesiones óseas infiltrativas.

Impresión diagnóstica:
Pequeños nódulos pulmonares bilaterales de naturaleza indeterminada. Leve enfisema pulmonar. Ateromatosis aortocoronaria.